Tomografía computada de tórax
Hallazgos: Vía aérea principal permeable. No se observa imágenes de condensación. Opacidades reticulares pulmonares bilaterales de predominio periférico, asociadas a tenues opacidades en vidrio esmerilado y bronquiolectasias por tracción, con un discreto gradiente craneocaudal. No se observa panalización. No se observa derrame pleural. Grandes vasos mediastínicos de calibre normal. Corazón de tamaño normal. Linfonodos mediastínicos de tamaño normal. No se visualiza el lóbulo tiroideo izquierdo. Disminución difusa de la densidad hepática, compatible con esteatosis.
Impresión diagnóstica: Enfermedad pulmonar difusa con elementos de fibrosis, con patrón de posible UIP. Entre los diagnósticos diferenciales se encuentran NSIP fibrosa y, menos probablemente, causa secundaria. De estimarse necesario, considerar estudio histológico.